TOMOGRAFÍA COMPUTADA DE TÓRAX
HALLAZGOS: Arbol traqueo bronquial principal permeable, con tubo orotraqueal a 3.6 cm de la carina. Atelectasias y condensaciones en los segmentos basales de ambos campos pulmonares y bandas atelectásicas en el lóbulo superior izquierdo. Moderado derrame pleural bilateral, no evidente en estudio previo. Pericardio sin alteraciones. Corazón de tamaño normal. Grandes vasos mediastínicos de calibre y trayecto normales. Aorta ascendente mide 27 mm de diámetro y la descendente 21 mm. El tronco de la arteria pulmonar mide 23 mm. No se observa linfonodos mediastínicos aumentados de tamaño. Fracturas costales a derecha, sin desplazamiento significativo. Sonda nasogástrica en esófago torácico, con extremo distal en estómago.
IMPRESIÓN: Fracturas costales derechas. Derrame pleural bilateral asociada a condensaciones atelectásicas bibasales, no evidentes en estudio previo.